Hallazgos: Arbol tráqueo bronquial principal permeable. Nódulo paracisural de 3 mm. de diámetro en el segmento lateral del lóbulo medio. Estructuras vasculares mediastínicas sin alteraciones. No se observa linfonodos mediastínicos aumentados de tamaño. Cámaras cardíacas de tamaño normal. No se observa derrame pleural. No se observa derrame pericárdico.
Impresión diagnóstica: Pequeño nódulo de naturaleza indeterminada en el lóbulo medio.